Hallazgos:
Han reaparecido focos de condensación parchados bilaterales de distribución periférica y peribroncovasculares, de predominio en lóbulos superiores, más acentuados a derecha, algunos marginados por vidrio esmerilados y engrosamiento septal interlobulillar. Enfisema paraseptal leve y trazas de enfisema centrolobulillar. Superficies pleurales y pericardio sin alteraciones. Corazón de tamaño normal. Grandes vasos mediastínicos de calibre conservado. Leve ateromatosis del arco aórtico y coronarias sin cambios. Adenopatías mediastínicas paratraqueales derechas y subcarinales de mayor tamaño respecto a estudio previo, miden hasta 18 mm en el grupo 4R. Esófago normal. Esqueleto torácico sin lesiones óseas traumáticas ni destructivas. Colelitiasis, sin cambios.

Impresión diagnóstica:
Hallazgos compatibles con recidiva de su neumonía eosinofila. Enfisema pulmonar bilateral sin cambios significativos. Adenopatías mediastínicas paratraqueales derechas y subcarinales. Resto del estudio sin cambios.